Hallazgos: Árbol tráqueo-bronquial principal permeable. Grandes vasos mediastínicos de trayecto y calibre normal. Calcificaciones aórtica parietales. Pulmones bien insuflados, sin imágenes de condensación. Pequeños focos de fibrosis en ambos ápices. No se observa derrame pleural ni neumotórax. Múltiples nódulos bilaterales, los mayores de 4 mm en segmento lateral del lóbulo medio y de 5 mm en segmento anteromedial basal de LII Linfonodos mediastínicos subcarinales y paraórticos calcificados. Corazón de tamaño en límite superior. Incidentalmente se observan dos granulomas calcificados hepáticos.
Impresión diagnóstica: Pequeños nódulos pulmonares bilaterales de naturaleza indeterminada. Linfonodos mediastínicos calcificados. Ateromatosis aórtica.